Hallazgos:
Tubo traqueal bien posicionado. Vía venosa central derecha con extremo distal en vena cava superior. Extenso compromiso pulmonar caracterizado por áreas parcheadas del relleno alveolar y en vidrio esmerilado. Derrame pleural bilateral de leve a moderada cuantía. No observo neumotórax.